Informe de TC de tórax

Descripción de hallazgos:
Examen técnicamente adecuado, con buena opacificación de la arteria pulmonar y sus ramas. No se observan defectos de llene en el árbol arterial pulmonar compatibles con trombos. Tronco de la arteria pulmonar de 23 mm de diámetro. Cámaras cardiacas de tamaño conservado, con relación VD/VI < 1. Aorta y troncos supraaórticos de trayecto y calibre conservados. Ovillo vascular adyacente apex del VI en el mediastino inferior sin cambios significativos. No se observan linfonodos mediastínicos aumentados de tamaño. Superficies pleurales y pericardio sin alteraciones. Árbol traqueo-bronquial principal permeable. Ha disminuido el compromiso parenquimatoso, respecto a estudio previo, actualmente la opacidades nodulares centrolobulillares se distribuyen principalmente en la regiones superiores de ambos campos pulmonares. No se observa foco de condensación ni lesiones cavitadas. Los nódulos sugerentes de granulomas residuales de hasta 8 mm (imagen 67) sin cambios significativos. Esqueleto torácico sin lesiones infiltrativas evidentes. Enfisema subcutáneo en relación al trayecto del catéter de DVP.

Impresión:
Examen sin evidencias de tromboembolismo pulmonar. TBC pulmonar con disminución del compromiso parenquimatoso al comparar con estudio previo. Malformación vascular en el mediastino, sin cambios.